TC de tórax
Hallazgos: Traquea y bronquios principales permeables, de calibre conservado. Leve enfisema paraseptal de ambos lóbulos superiores. No se observan focos de condensación ni nodulos. No se observan áreas de vidrio esmerilado presentes en examen previo. Vasos mediastínicos de calibre conservado. La arteria pulmonar mide 24 mm, la aorta ascendente 24 mm y la descendente 23 mm. No se observan linfonodos mediastínicos, hiliares ni parietales aumentados de tamaño. Corazón de tamaño normal. Pericardio y pleura sin alteraciones. Esofagoyeyuno anastomosis sin alteraciones. Estructura ósea sin hallazgos patológicos.
Impresión: Examen sin hallazgos significativos.